TC de tórax
Hallazgos: Se logra adecuado contraste a nivel de arteria pulmonar y ramas segmentarias. No se observan defectos de llene sugerentes de trombos. Dilatación del tronco de la arteria pulmonar (mide 46 mm de diámetro) y de sus ramas segmentarias. Leve dilatación de las arterias bronquiales. Cámaras cardiacas de tamaño normal, no se observa desviación septal. Relación VD/VI mayor a 1. Árbol tráqueo-bronquial principal permeable. A nivel del parénquima pulmonar se observa patrón en mosaico en forma difusa bilateral, de mayor cuantía a derecha. No se observan focos de condensación. Múltiples bronquiectasias a nivel de ambos lóbulos superiores y en el segmento medial del lóbulo medio. Atelectasia del lóbulo inferior izquierdo de aspecto cicatricial. No se observa derrame pleural. Linfonodos mediastínicos de tamaño normal, algunos de ellos calcificados en posición paratraqueal izquierda.
Impresión: Examen negativo para tromboembolismo pulmonar. Signos de hipertensión pulmonar severa. Bronquiectasias a nivel de ambos lóbulos superiores y en el segmento medial del lóbulo medio. Atelectasia del lóbulo inferior izquierdo de aspecto secuelar.